Hallazgos:
Examen limitado por artefacto de movimiento respiratorio. Pulmones hipoinsuflados. Vía aérea traqueobronquial principal permeable. Opacidades en vidrio esmerilado parcheadas bilaterales y atelectasia parcial del segmento medial del lóbulo medio Atelectasia parcial y pequeñas áreas de relleno alveolar en el segmento basal posterior del lóbulo inferior derecho y en el lóbulo inferior izquierdo. Superficie pleural sin alteraciones. Corazón aumentado de tamaño. Pericardio de características conservadas. Tronco de la arteria pulmonar aumentado de calibre, mide 34 mm. Linfonodo paratraqueal inferior derecho aumentado de tamaño, mide 11 mm. Placas de ateroma calcificadas en aorta torácica, ramas supraaórticas, arteria descendente anterior y circunfleja. Tiroides aumentada de tamaño, con un nódulo hipodenso en el lóbulo izquierdo de 16 mm. Aerobilia, ya presente en TC previa. Nódulo hipodenso renal derecho de 24 mm, posiblemente quiste y nódulo hiperdenso renal izquierdo de 5 mm, no visible en examen previo.

Impresión:
Signos de hipertensión pulmonar. Atelectasia parcial y áreas de relleno alveolar en lóbulos inferiores. Opacidades en vidrio esmerilado bilaterales, que pueden estar dadas por hipoinsuflación o hipertensión pulmonar. Cardiomegalia. Bocio nodular. Ateroesclerosis aórtica, de ramas supraaórticas y de arterias coronarias. Aerobilia. Nódulos renales bilaterales.